Hallazgos: Árbol traqueo- bronquial principal permeable. No se observa focos de condensación. Cisura accesoria derecha. Finas opacidades centrolobulillares en lóbulo inferior derecho de aspecto inflamatorio. Nódulo en vidrio esmerilado de 6 mm en lóbulo superior derecho (imagen 80). Nódulo parcialmente calcificado de 5 mm en segmento anterior de lóbulo superior derecho (imagen 193). Otros pequeños nódulos calcificados bilaterales, benignos. Atelectasias lineales subsegmentarias bibasales. Superficies pleurales y pericardio sin alteraciones. Corazón de tamaño normal. Calcificación de arterias coronarias. Grandes vasos mediastínicos de trayecto y calibre normales. Placas calcificadas en la raíz aórtica. Placas calcificadas y no calcificadas en el arco aórtico, aorta descendente y troncos supraaórticos. Linfonodos mediastínicos paraaórticos, paratraqueales, hiliares y subcarinales de hasta 10 mm. Linfonodos retro esofágicos de hasta 8 mm. Adenopatías hiliares bilaterales de hasta 15 mm. Esqueleto torácico sin lesiones traumáticas ni destructivas.
Impresión: Adenopatías hiliares, inespecíficas. Nódulo pulmonar subsólido de naturaleza indeterminada, se sugiere controlar. Tenues focos de bronquiolitis hacia lóbulo inferior derecho. Ateromatosis aortocoronaria y de troncos supraaórticos.